TC de tórax

Hallazgos:
Vía aérea principal permeable. Leve engrosamiento paredes bronquiales. No se observa imágenes de condensación. Pequeños nódulos sólidos de 3 y 4 mm en los segmentos superior y basal posterior del lóbulo inferior izquierdo, respectivamente (imágenes 90 y 198). Nódulo calcificado de 2 mm (imagen 165) en el lóbulo medio, benigno. Área de menor atenuación en el parénquima, más evidente en lóbulos inferiores, sugerente atrapamiento aéreo Superficies pleurales y pericardio sin alteraciones. Corazón de tamaño normal. Ateromatosis cálcica de vasos coronarios. Grandes vasos mediastínicos permeables, de calibre normal. El tronco arteria pulmonar mide 20 mm. Ateromatosis aórtica y de vasos supraaórticos. No se observan linfonodos mediastínicos mayores de 10 mm. No se identifican lesiones óseas de aspecto infiltrativo. Hipercifosis de la columna dorsal. Dilatación focal del esófago torácico en su tercio medio. Aumento de tamaño del lóbulo tiroideo izquierdo con múltiples nódulos de hasta 9 mm. Riñón izquierdo con lesión nodular hipodensa de 9 mm.

Impresión diagnóstica:
Leve engrosamiento bronquial y signos de atrapamiento aéreo. Ateromatosis aortocoronaria y de vasos supraaórticos. Bocio tiroideo.